TC de tórax
Hallazgos: Vía aérea principal permeable. Leve engrosamiento de las paredes bronquiales bilateral. No se observa imágenes de condensación. Fenómenos atelectásicos en língula y lóbulos inferiores. Algunos nódulos pulmonares bilaterales menores de 4 mm. Grandes vasos mediastínicos de calibre conservado, con extensas placas de ateroma parietales aórticas y en tronco supraaórticos. Aumento de tamaño de la aurícula izquierda. Calcificaciones en arterias coronarias y plano valvular aórtico. Linfonodos mediastínicos de tamaño normal. Pequeña hernia hiatal por deslizamiento. Lesión hipodensa subdiafragmática en íntomo contacto con el parénquima hepático con calcificaciones periféricas y contenido adiposo de aproximadamente 7.7 x 1.7 de grosor, de aspecto secuelar Lesiones focales hipodensas renales izquierdas, la mayor de 45 mm, de aspecto quístico. Hernia diafragmática posterior derecha, con contenido adiposo.
Impresión: Crecimiento de la aurícula izquierda. Ateromatosis cálcica aórtica, de tronco supraaórticos y arterias coronarias.